INFORME DE TC DE TÓRAX

DESCRIPCIÓN DE HALLAZGOS:
Árbol traqueo-bronquial principal permeable. Nódulos calcificados el pulmón derecho, de carácter benigno. No se identifica imágenes de condensación ni nódulos sospechosos. Superficies pleurales y pericardio sin alteraciones. Corazón de tamaño normal. Grandes vasos mediastínicos de trayecto y calibre normales. No se observa linfonodos mediastínicos aumentados de tamaño. Linfonodos hiliares derechos calcificados. Esqueleto torácico sin lesiones traumáticas ni infiltrativas.

IMPRESIÓN:
Sin hallazgos de significado patológico.